Descripción de hallazgos:
Árbol traqueo bronquial principal permeable. La lesión primaria, correspondiente a masa del segmento apical del LSD actualmente presenta forma alargada, mide 28 x 10 mm , lo que presenta estabilidad con respecto a estudio precedente. No se observan otros focos de condensación pulmonar, ni otros nódulos sospechosos. Adenopatía hiliar derecha de aproximadamente 13 mm, sin cambios. Nódulo en el plano pleural de 11 mm a nivel del 5to espacio intercostal posterior derecho, lo que representa un leve crecimiento respecto a estudio precedente en que medía 9 mm. Grandes vasos mediastínicos de calibre y trayecto normales. Corazon de tamaño normal. Pericardio sin alteraciones. Cambios degenerativos de columna dorsal. Esclerosis del arco posterior de la 7ma costilla derecha, sin cambios.

Impresión diagnóstica:
Control de neoplasia diseminada, lesión primaria estable en tamaño. Mínimo incremento de tamaño de nódulo pleural derecho. Adenopatía hiliar derecha, e imagen esclerótica costal estables.